Hallazgos: No se identifican defectos de llene en el árbol arterial pulmonar sugerentes de tromboembolismo pulmonar. Corazón de tamaño normal. Con relación VI/VD mayor a 1. Tronco de la arteria pulmonar mide 23 mm de diámetro. Aorta de calibre normal. Placa ateromatosa calcificada aislada en el origen de la arteria subclavia izquierda. Ateromatosis cálcica coronaria. No se identifican adenopatías mediastínicas ni hiliares. Árbol traqueo-bronquial principal permeable. Pleuras y pericardio sin alteraciones. Pulmones adecuadamente insuflados. Parénquima pulmonar sin imágenes de condensación. Tampoco se observan nódulos sospechosos. Fracturas antiguas consolidadas de los arcos costales anteriores de la segunda y tercera costilla derechas. No se observan otras lesiones óseas traumáticas ni destructivas. En los segmentos abdominales visibles se identifican divertículos de colon sin signos de complicación.
Impresión: Examen sin signos de tromboembolismo pulmonar. Fracturas antiguas consolidadas de la segunda y tercera costilla derechas. Ateromatosis cálcica coronaria. Divertículos de colon sin signos de complicación.